TC de tórax
Hallazgos: Árbol traqueobronquial principal permeable. No se observan imágenes de condensación. Nódulo sólido de 6 mm en segmento apical de lóbulo superior derecho (imagen 19). Nódulo sólido de 5 mm en el segmento basal lateral del lóbulo inferior derecho (imagen 216). Nódulo de 5 mm en el segmento inferior de la língula, de aspecto poligonal, sugerente de linfonodo intrapulmonar (imagen 166). Múltiples granulomas calcificados bilaterales. Leve enfisema paraseptal. Superficies pleurales y pericardio sin alteraciones. Corazón de tamaño normal. Grandes vasos mediastínicos de calibre y trayecto normales. Pequeñas placas ateromatosas calcificadas en arco aórtico. No se observan linfonodos mediastínicos ni hiliares aumentadas de tamaño. No se observan lesiones óseas traumáticas ni destructivas.
Impresión diagnóstica: Nódulos pulmonares derechos, de naturaleza indeterminada. Leve enfisema paraseptal. Se sugiere controlar.